TC de tórax
Hallazgos: Leve artefacto por movimiento respiratorio. Vía aérea principal permeable. No se observa condensaciones ni nódulos pulmonares sospechosos. Bandas atelectásicas bibasales. No se observa derrame pleural. Superficie pleural sin alteraciones. Grandes vasos del mediastino permeables. Placas de ateroma parietales calcificadas en la aorta. Corazón con aumento de tamaño la aurícula izquierda. No se observa derrame pericárdico. Linfonodos mediastínicos de tamaño normal. Esqueleto torácico sin lesiones infiltrativas. Secuelas de fracturas costales bilaterales.
Impresión: Ateromatosis aórtica. Cardiomegalia.